TC DE TÓRAX
HALLAZGOS: Árbol traqueo-bronquial principal permeable. Pulmones adecuadamente insuflados, sin imágenes de condensación. No se observan nódulos sospechosos mayores a 4 mm, especialmente no se observa el nódulo descrito en examen previo. Algunas opacidades en vidrio esmerilado en el lóbulo inferior derecho, en el lóbulo medio y en menor medida en el lóbulo inferior izquierdo. Superficies pleurales y pericardio sin alteraciones. Corazón de tamaño normal. Grandes vasos mediastínicos de trayecto y calibre normales. Ateromatosis aortica cálcica leve. No se observan Linfonodos mediastínicos aumentados de tamaño. Esqueleto torácico sin lesiones traumáticas ni infiltrativas evidentes.
IMPRESIÓN: Las opacidades parenquimatosas en vidrio esmerilado descritas son inespecíficas, pueden estar en el contexto de un compromiso inflamatorio-infeccioso en ese nivel.